Tomografía computada de tórax
Hallazgos: Árbol traqueo-bronquial principal permeable. Leve engrosamiento bronquial en lóbulos inferiores, algunas imágenes de impactación mucosa en bronquios subsegmentarios y leve dilatación bronquial. No se observa foco de condensación ni nódulos sospechosos mayores de 5 mm. Leve enfisema centrolobulillar y paraseptal bilateral de predominio en lóbulos superiores. Discreto engrosamiento septal liso bilateral, posiblemente congestivo. Leve derrame pleural bilateral con atelectasias subsegmentarias de los lóbulos inferiores. Corazón de tamaño normal. Calcificación del anillo valvular aórtico y en vasos coronarios. Pericardio sin alteraciones. Grandes vasos mediastínicos de trayecto y calibre conservados. Múltiples placas de ateroma calcificadas y otras hipodensas en el arco aórtico y aorta descendente, estas últimas de superficie irregular y aspecto vulnerable. No se observan adenopatías mediastínicas. En el esqueleto torácico sin lesiones óseas destructivas. Glándula tiroides con múltiples nódulos hipodensos.
Impresión: Algunos signos de congestión pulmonar y leve derrame pleural bilateral. Enfisema pulmonar leve. Ateromatosis aortica y coronaria con placas irregulares en la aorta descendente. Nódulos tiroideos bilaterales.